TC de tórax

Hallazgos:
Examen limitado por artefacto de movimiento respiratorio y estudio en espiración. Vía aérea principal permeable. Algunos nódulos pulmonares bilaterales menores de 4 mm. Pequeñas opacidades de relleno alveolar nodulares en los lóbulos inferiores. No se observa derrame pleural. Grandes vasos mediastínicos permeables y de calibre conservado, con elongación de la aorta y los troncos supraaórticos, con placas de ateroma parietales parcialmente calcificadas. Corazón levemente aumentado de tamaño. Linfonodo paracardíaco izquierdo de 6 mm. Tiroides aumentada de tamaño, principalmente a expensas del lóbulo derecho, con algunas imágenes nodulares hipodensas, la mayor de aproximadamente 41 mm a derecha y otras imágenes similares más pequeñas en su polo inferior que se extienden hacia el mediastino anterior y desplazan la tráquea hacia la derecha. Nódulo hipodenso en el mediastino anterior de aproximadamente 15 mm de diámetro mayor, homogéneo que no cambia significativamente con uso de contraste. Pequeña hernia hiatal por deslizamiento. No se observan lesiones óseas destructivas en el tórax.

Impresión:
Bocio nodular con componente endotorácico. Nódulo del mediastino anterior de naturaleza indeterminada. Podría corresponder a una lesión dependiente del timo. Pequeños nódulos pulmonares bilaterales de naturaleza indeterminada. Ateromatosis cálcica aórtica y de troncos supraaórticos.